TC de tórax
Hallazgos: Árbol traqueo bronquial principal de calibre normal y permeable. Tubo oro traqueal con extremo a 6 cm aproximadamente de la carina. Pulmones moderadamente insuflados. Condensación prácticamente global del lobulo inferior derecho y de la casi totalidad de los segmentos basales del lobulo inferior izquierdo, ambos asociados a extenso derrame pleural. Focos parchados bilaterales de densidad en vidrio esmerilado. Pequeñas imágenes de enfisema paraseptal hacia los ápices pulmonares. No hay evidencias de neumotórax. Grandes vasos mediastínicos de configuración habitual. Algunos linfonodos mediastínicos, de tamaño dentro de límite normal. Corazón de tamaño normal, sin evidencias de derrame pericárdico.
Impresión: Focos de condensación pulmonar en los lóbulos inferiores asociado a moderado derrame pleural , probablemente como fenómeno de atelectasia pasiva. Focos en vidrio esmerilado parchados bilaterales de aspecto inespecifico.